Informe de TC de tórax
Hallazgos: Atelectasia cicatricial del lóbulo superior derecho, sin variaciones.Nódulos pulmonares sin cambios. Enfisema pulmonar. El stent metálico izquierdo no ha cambiado de posición y presenta escasa cantidad de secreciones en su interior. Distal a éste se observa impactación mucosa de la vía aérea. En la región inferior pulmonar izquierda se observan opacidades de relleno alveolar y aumento de densidad en vidrio esmerilado, con aspecto de una neumonia. Leve derrame pleural izquierdo. La imagen de partes blandas que rodea el bronquio izquierdo y las adenopatías descritas en examen anterior, no presentan cambios.
Impresión diagnóstica: Ca pulmonar en tratamiento. Stent metálico en el bronquio izquierdo. Condensación basal izquierda con aspecto de un foco neumónico. Leve derrame pleural izquierdo. Nódulos pulmonares y compromiso mediastínico sin variaciones.